TC DE TÓRAX
HALLAZGOS: Árbol traqueo bronquial principal permeable. A nivel del segmento superior de la língula se identifican algunas opacidades centrolobulillares asociadas a discreto engrosamiento bronquial. No se observan imágenes de condensación. Se identifican dos nódulos en el segmento basal, anterior y medial del lóbulo inferior derecho de 4 y 8 mm respectivamente (IMG 90 y 95). Nódulo pulmonar sólido en el segmento basal posterior del lóbulo inferior izquierdo de 5 mm. (Im 105). Nódulo de 5 mm en el LSI (Im 58) No se observa derrame pleural. Mínimo derrame pericárdico laminar. Corazón de tamaño normal. Ateromatosis de arterias coronarias. Dilatación de la aorta ascendente, mide hasta 4.1 cm. Resto de grandes vasos mediastínicos de calibre y trayecto normales. Placas de ateroma parcialmente calcificadas, hipodensas, a nivel de la aorta ascendente, arco aórtico y aorta descendente, con un grosor máximo de hasta 5 mm, y de superficie irregular, predominantemente en aorta torácica descendente distal. No se observa linfonodos mediastínicos aumentados de tamaño. Esqueleto torácico sin lesiones óseas de aspecto agresivo. Aparente fracturas costales derechas antiguas.
IMPRESIÓN: Leves cambios inflamatorios en el LSI. Nódulos pulmonares de naturaleza indeterminada. Ateromatosis aorto coronaria con placas complejas en aorta descendente. Se sugiere controlar.